INFORME DE TC DE TÓRAX
HALLAZGOS: Examen técnicamente adecuado, con buena opacificación de la arteria pulmonar y sus ramas. No se observan defectos de llene endovasculares en el árbol arterial pulmonar compatibles con trombos. Tronco de la arteria pulmonar de 30 mm de diámetro. Relación VD/VI < 1. Ambos valores en rango normal. Grandes vasos mediastínicos sin alteraciones. Linfonodos mediastínicos de tamaño normal. Corazón de tamaño normal. Superficies pleurales y pericardio sin alteraciones. Árbol traqueo-bronquial principal permeable. Atelectasias segmentarias basales posteriores bilaterales. Esqueleto torácico sin lesiones. Signos de bypass gástrico no resectivo. Adyacente a la curvatura mayor del estómago excluido se observa una colección densa de 10,7 x 7,8 cm, que puede corresponder a un hematoma. Se observan algunas burbujas de gas extraluminales en contexto postquirúrgico.
IMPRESIÓN DIAGNÓSTICA: Examen negativo para tromboembolismo pulmonar. Atelectasias segmentarias basales posteriores bilaterales. Colección densa adyacente a la curvatura mayor del estómago excluido, que puede corresponder a un hematoma.